Hallazgos: No se observa cambios en los pequeños nódulos pulmonares del lóbulo inferior izquierdo y la língula. Tampoco se observa variación en los discretos engrosamientos pleurales de la base izquierda. El árbol tráqueo bronquial principal se observa permeable. Las estructuras vasculares mediastínicas no presentan alteraciones. Corazón de tamaño normal. Finas calcificaciones en la arteria coronaria izquierda.